Descripción de hallazgos: La raíz aórtica es de calibre normal, mide 2,8 cm en el anillo, 4 cm en el plano sinusal y 3,7 cm en la unión sino-tubular . Calcificaciones en los velos valvulares aórticos. Discreta dilatación de la aorta ascendente, alcanzando 4 cm de diámetro. Dilatación del lumen del arco aórtico que alcanza un diámetro máximo de 4.6 cm y presenta un trombo mural. A nivel del istmo disminuye la dilatación, con un diámetro de aproximadamente 3, 2 cm . En su tercio medio, la aorta descendente tiene un diámetro de aproximadamente 3,2 cm Los troncos supraaórticos se ven permeables, con emergencia habitual. Dlatación del tronco arterial braquiocefálico, que alcanza un calibre máximo de 24 mm. Placas ateromatosas calcificadas en el arco aórtico, aorta descendente y troncos supraaórticos que no comprometen el calibre luminar. Enfisema paraseptal y centrolobulillar comprometiendo fundamentalmente los lóbulos superiores.